Tomografía computada de tórax
Hallazgos: Buena opacificación de la arteria pulmonar y sus ramas. No se observa defectos de llene en el árbol arterial pulmonar compatibles con trombos. Tronco de la arteria pulmonar de 23 mm de diámetro. Cámaras cardiacas de tamaño conservado, con relación VD/VI < 1. Calcificación del anillo mitral. Pericardio sin alteraciones. Ateromatosis aórtica y de vasos coronarios. No se observa adenopatías mediastínicas. Pequeño linfonodos hiliares bilaterales de hasta 7 mm. Árbol traqueo-bronquial principal permeable. Evaluación del parénquima pulmonar limitada por escasa insuflación, sin embargo, se observa opacidades reticulares bilaterales de distribución periférica mayor hacia las bases, asociando la presencia de algunas bronquiolectasias por tracción y opacidades en vidrio esmerilado parcheado, que no ha variado significativamente respecto a examen previo. No se observa fenómenos categóricos de panalización. No se observa nódulos pulmonares sospechosos. No se observa derrame pleural. Placas pleurales calcificadas, bilaterales, algunas en relación a la superficie diafragmática derecha. Esqueleto torácico sin lesiones de aspecto agresivo. Leve acuñamiento de cuerpos vertebrales dorsales inferiores.
Impresión: Examen sin evidencias de tromboembolismo pulmonar. Signos de enfermedad pleural relacionada al asbesto. Compromiso intersticial pulmonar que podría corresponder a una manifestación de asbestosis. Ateromatosis aórtica y de vasos coronarios.